Hallazgos:
Árbol traqueobronquial principal permeable. No se identifican focos de condensación ni nódulos pulmonares de aspecto sospechoso. Se identifican algunas opacidades en vidrio esmerilado periféricas en situación dependiente, probablemente por a hipoventilación. Superficies pleurales y pericardio sin alteraciones. Corazón de tamaño normal. Grandes vasos mediastínicos de trayecto de calibre normal. Ateromatosis coronaria. No se identifican linfonodos mediastínicos mayores de 10 mm. No se observan lesiones óseas de aspecto agresivo. En los segmentos visibles del abdomen se identifica colecistolitiasis, lesiones hipodensas de aspecto quísticas hepáticas de hasta 25 mm y renal izquierda de 64 mm, además identifica una lesión redondeada de 20 mm y 25 UH en el polo superior del riñón derecho, que en ecografía del 2011 corresponde a un quiste renal.

Impresión diagnóstica:
Examen negativo para neumonía por COVID. Ateromatosis coronaria. Colecistolitiasis. Lesiones de aspecto quísticas hepáticas y renales.